HALLAZGOS:
Raíz aórtica de morfología tricúspide, con diámetro aproximado de 40 mm. Aorta ascendente tubular de calibre normal, alcanzando 32 mm. El arco aórtico que un diámetro de 30 en segmento transverso. La aorta descendente proximal de un diámetro 33 mm, presentan una dilatación progresiva alcanzando 36 mm en tercio medio, y 50 mm en la unión toracoabdominal. Ateroma de superficie irregular, y una pequeña imagen de disección localizada en el tercio medio de la aorta descendente torácica, la cual es tortuosa. Los troncos supraaórticos permeables de calibre normal. Arteria pulmonar de calibre conservado. Corazón de tamaño normal. No observo adenopatías hiliares, ni mediastínicas. Tráquea y grandes bronquios permeables, de calibre normal. Pulmones poco insuflados, banda atelectásica basal izquierda.

IMPRESIÓN DIAGNÓSTICA:
Ateromatosis aortocoronaria. Dilatación aneurismática de la aorta torácica descendente distal.